INFORME DE TC DE TÓRAX
HALLAZGOS: Vía aérea principal permeable. Leve dilatación bronquial en el segmento anterior del lóbulo superior derecho. Se identifican numerosos nódulos centrolobulillares con morfología de "árbol en brote". Pequeños nódulos parcialmente calcificados en los segmentos basales del LII y en el LID de hasta 4 mm (imagen 220), benignos, asociados a finas bandas parenquimatosas. Escasas calcificaciones dendritiformes lingulares inferiores y en el segmento lateral del LM. No se observa imágenes de condensación ni nódulos sospechosos. No se observa derrame pleural ni pericárdico. Corazón de tamaño normal. Ateromatosis de vasos coronarios. Grandes vasos mediastínicos de calibre normal. El tronco de la arteria pulmonar mide 20 mm. Ateromatosis aórtica y de vasos supraaórticos. No se identifican linfonodos mediastínicos aumentados de tamaño. Calcificación de linfonodos paratraqueales e hiliar derechos. No se observa lesiones óseas de aspecto destructivo. Fractura antigua del aspecto anterior del 2° y 3° arcos costales izquierdos. Bocio leve. Hígado con una lesión hipodensa de aspecto quístico en el segmento IVa, mide 27 mm. Calcificación en el hilio renal derecho, posiblemente vascular.
IMPRESIÓN DIAGNÓSTICA: Ateromatosis aortocoronaria y de vasos supraaórticos. Se recomienda controlar.